TC de tórax

Descripción de hallazgos:
Se logra adecuado contraste a nivel de arteria pulmonar y ramas segmentarias. No se observan defectos de llene sugerentes de trombos. Arteria pulmonar a nivel de la bifurcación de calibre normal. Cámaras cardiacas de tamaño normal, sin desviación de septo y con relación VD/VI menor a 1. Árbol tráqueo-bronquial principal permeable. Grandes vasos mediastínicos de trayecto y calibre normal. Ateromatosis cálcica de arco aórtico y aorta descendente. Pulmones bien insuflados, sin imágenes de condensación ni nódulos mayores a 3mm. No se observa derrame pleural. No se observa linfonodos mediastínicos aumentados de tamaño. Imágenes quísticas de hasta 13 mm en segmentos visibles del hígado.

Impresión:
Examen negativo para tromboembolismo pulmonar. Ateromatosis cálcica de arco aórtico y aorta descendente. Quistes hepáticos.